TC DE TÓRAX

HALLAZGOS:
No se observan defectos de llene en el árbol arterial pulmonar compatibles con trombos. Tronco de la arteria pulmonar de 37 mm de diámetro. Corazón aumentado de tamaño, con relación VD/VI < 1. Grandes vasos mediastínicos sin alteraciones. Ateromatosis aórtica y de troncos supraaórticos. No se observan linfonodos mediastínicos aumentados de tamaño. Superficies pleurales y pericardio sin alteraciones. Ascenso del hemidiafragma derecho. Se observa densidad líquida y nivel en el bronquio itermediario derecho y los bronquios para el lóbulo inferior derecho. Condensación y atelectasia en el lóbulo medio. Atelectasia subsegmentaria en el lóbulo inferior derecho. Nódulos calcificados en ambos lóbulos superiores. Aumento de la cifosis dorsal con acuñamiento anterior del cuerpo vertebral de D4 el que presenta una lesión esclerótica de 8mm. Dilatación de la vía biliar de 9mm en el colédoco sin una causa obstructiva evidente. Nódulo suprarrenal derecho de 35mm, de mayor tamaño que en examen de julio de 2014.

IMPRESIÓN:
Examen sin evidencias de tromboembolismo pulmonar. Tronco de la arteria pulmonar aumentado de calibre. Ascenso del hemidiafragma derecho. Ocupación del bronquio intermediario y de los bronquios del LID por densidad líquida. Condensación y atelectasia en el lóbulo medio. Atelectasia subsegmentaria en el lóbulo inferior derecho. Lesión esclerótica de 8mm en el cuerpo vertebral de D4 de aspecto inespecífico. Nódulo suprarrenal derecho de mayor tamaño que en examen de julio de 2014. Aumento de la cifosis dorsal con acuñamiento anterior del cuerpo vertebral de D4. Dilatación de la vía biliar sin una causa obstructiva evidente. Ateromatosis aórtica y de troncos supraaórticos.